TC de tórax

Descripción de hallazgos:
Traquea y bronquios principales permeables. No se observan condensaciones. Pequeños nódulos pulmonares bilaterales menores de 4 mm. Superficies pleurales lisas. Corazón de tamaño normal. Pericardio sin alteraciones. Grandes vasos mediastínicos de calibre conservado. El tronco de la arteria pulmonar mide 20mm. Algunas placas de ateroma calcificadas en aorta torácica y ramas supraaórticas. No se identifican linfonodos mediastínicos aumentados de tamaño. Colelitiasis. No se aprecian lesiones óseas destructivas.

Impresión:
Pequeños nódulos pulmonares bilaterales, de aspecto inespecífico. Colelitiasis.